DESCRIPCIÓN DE HALLAZGOS:
Vía aérea principal permeable. No se observa focos de condensación. Cisura accesoria en el lóbulo inferior derecho. Pequeño nódulo pulmonar sólido en el segmento basal posterior del lóbulo inferior izquierdo de 4 mm (imagen 200). Nódulo calcificado pequeño paracisural derecho, benigno. Superficie pleural lisa, sin derrame. Grandes vasos mediastínicos permeables y de calibre normal. Corazón de tamaño normal, no se observa derrame pericárdico. No se observaron adenopatías. Sin lesiones óseas de carácter agresivo. Pequeña hernia hiatal por deslizamiento.

IMPRESIÓN:
Pequeño nódulo pulmonar basal izquierdo, de naturaleza indeterminada.